TOMOGRAFÍA COMPUTADA DE TÓRAX

HALLAZGOS:
Árbol traqueo-bronquial permeable. Persisten las bandas densas y los fenómenos de retracción descritos en el examen del 2014 en los lóbulos superiores y lóbulo medio, sin cambios significativos. No se observa imágenes de condensación ni nódulos mayores de 4 mm. Superficies pleurales sin alteraciones. Disminución de calibre de las venas yugular interna y subclavia izquierdas, ya presente en estudios previos. Calcificaciones parietales aórticas y en troncos supraaórticos. No se observa linfonodos mediastínicos ni hiliares mayores de 10 mm. Linfonodos paraaórtico y subaórticos de leve mayor tamaño que en el examen previo (de 5 a 7 mm). Corazón de tamaño normal. Calcificaciones coronarias. No se observa derrame pericárdico. Esqueleto torácico sin lesiones de aspecto agresivo. Secuela de fractura en 6° arco costal anterior derecho, sin cambios. Solución de continuidad de la piel asociada a aumento de volumen y densidad de las partes blandas de la pared torácica anterior paraesternal derecha, comprometiendo hasta el plano osteocartilaginoso. Signos de mastectomía bilateral. Engrosamiento del plano cutáneo de la región pectoral izquierda. Nódulos hepáticos izquierdos hipodensos de aspecto quístico. El resto del estudio no muestra nuevos hallazgos de relevancia que consignar.

IMPRESIÓN:
Cambios post actínicos pulmonares en lóbulos superiores y lóbulo medio, sin variaciones. Compromiso de partes blandas de la pared torácica anterior paraesternal derecha, compatible con diagnóstico de derivación. Ateromatosis aortocoronaria.